Hallazgos: Tráquea y bronquios permeables, de calibre normal. Parénquima pulmonar de estructura conservada, sin focos de condensación. En ambos hemitórax se observan placas pleurales, a derecha de morfología nodular y con calcificaciones, algunas de ellas en la región anterior de 7 mm y otra en la región posterior de 16 mm, ambas también presentes en estudio previo y que no presentan variaciones. Grandes vasos de trayecto y calibre normal. Ateroesclerosis aórtica y de arterias coronarias. Corazón de tamaño normal. Pericardio discretamente engrosado. Linfonodos hiliares y mediastínicos normales. Pequeña hernia hiatal por deslizamiento.
Impresión: Placas pleurales bilaterales, dos de ellas de morfología nodular a derecha, sin cambios al comparar con estudio anterior. Su aspecto es compatible con enfermedad pleural relacionada al asbesto. Hernia hiatal. Aterosclerosis aórtica y coronaria.